INFORME DE TC DE TÓRAX

HALLAZGOS:
Tráquea y bronquios permeables, de calibre conservado. Cambios cicatriciales post-quirúrgicos en el lóbulo superior derecho. No se observan focos de condensación ni nódulos sospechosos. Superficies pleurales normales, sin derrame. Grandes vasos del mediastino de trayecto y calibre conservado. Placas de calcio en la pared aórtica. Corazón de tamaño normal. Calcificaciones en la válvula aórtica. No se observan linfonodos hiliares o mediastínicos aumentados de tamaño. No se identifican lesiones óseas destructivas. Pequeña hernia de Bochdalek con contenido adiposo.

IMPRESIÓN DIAGNÓSTICA:
Cambios cicatriciales de resección de nódulo pulmonar en el lóbulo superior derecho.